HALLAZGOS:
Vía aérea central permeable. Foco de condensación en el segmento basal anterior y lateral derecho con componente atelectásico . Banda atelectásica en língula y lóbulo medio. No se observan nódulos pulmonares mayores de 4 mm. No se observa derrame pleural ni neumotórax. Grandes vasos mediastínicos de trayecto y calibre normales. Se observan algunas placas de ateroma calcificadas a nivel del arco y aorta descendente. Corazón aumentado de tamaño, presenta una válvula protésica mitral. Cambios postquirúrgicos determinados por esternotomía con alambres continuos. No se observa derrame pericárdico. Se identifican algunos linfonodos mediastínicos de hasta 7 mm., a nivel pre-traqueal.

IMPRESIÓN DIAGNÓSTICA:
Examen sin evidencias de enfermedad pulmonar difusa. Se observan atelectasias bilaterales con un foco de condensación y atelectasia basal derecho. Cardiomegalia. Válvula protésica mitral y cambios postquirúrgicos. Ateromatosis aórtica.